TC DE TÓRAX

HALLAZGOS:
Árbol tráqueo-bronquial principal permeable. Grandes vasos mediastínicos de trayecto y calibre normal. Pulmones bien insuflados, sin imágenes de condensación. Pequeñas densidades centrolobulillares bilaterales distribuidas principalmente en los lóbulos superiores. Imágenes de enfisema centrolobulillar también predominantes en los lóbulos superiores, mezcladas con pequeñas imágenes quísticas de similar tamaño, de paredes finas. Tenue opacidad en vidrio esmerilado de distribución difusa bilateral, áreas de atrapamiento aéreo en lóbulo medio y en ambos lóbulos inferiores, asociado a algunas bronquiolectasias. Nódulos calcificados bilateral menores de 4 mm. Nódulo sólido periférico de 7 mm en segmento basal anterior del lóbulo inferior derecho. No se observa derrame pleural. Algunos linfonodos mediastínicos paraaórticos y paratraqueales con diámetro menor a 1 en su eje menor. Corazón de tamaño normal.

IMPRESIÓN DIAGNÓSTICA:
Enfisema centrolobulillar. Las imágenes quísticas de paredes finas pueden corresponder también a enfisema o manifestación de Histiocitosis de celulas de Langerhans. Nódulo sólido en lóbulo inferior derecho de natulareza indeterminada.